INFORME DE TC DE TÓRAX
DESCRIPCIÓN DE HALLAZGOS: Árbol traqueo-bronquial principal permeable. Leve engrosamiento difuso de las paredes bronquiales. Pulmones sin imágenes de condensación. Persisten los nódulos sólidos pulmonares derechos, sin cambios. El mayor de ellos de 9 mm en el segmento anterior del lóbulo superior (imagen 125), y en el segmento superior del lóbulo inferior (imagen 161). No han variado los nódulos calcificados izquierdos descritos previamente, el mayor de ellos ubicado en el segmento lingular de 30 x 33 mm (imagen 167) y otro paracisural de 20 mm. Cambios quirúrgicos y material de sutura en el pulmón derecho. No se observa derrame pleural ni pericárdico. Corazón de tamaño normal. Grandes vasos mediastínicos de trayecto y calibre normales. No se observa adenopatías mediastínicas. Reservorio de quimioterapia en la región pectoral derecha con extremo distal en vena cava superior. Gran hernia hiatal con ascenso del fondo y cuerpo gástrico, cuerpo y cola pancreáticas y asas de colon al tórax. Esqueleto torácico sin lesiones infiltrativas. Secuelas de fracturas costales anteriores derechas y fractura con signos de consolidación en evolución del sexto arco costal anterior izquierdo.
IMPRESIÓN DIAGNÓSTICA: Control de nódulos pulmonares bilaterales, sin cambios respecto a estudio previo. Gran hernia hiatal. Fracturas costales bilaterales.